Descripción de hallazgos:
Tráquea y bronquios centrales permeables. Atelectasias pulmonares en ambas bases, mínimo derrame pleural bilateral. Enfisema pulmonar de carácter leve y predominio en lóbulos superiores. No observo nódulos pulmonares de carácter sospechoso. Hay una fina lámina de gas en el espacio retroesternal, compatible con cambios postquirúrgicos. Leve ateromatosis de la aorta torácica. Corazón de tamaño normal. Arteria pulmonar de calibre norma, sin defectos de llene, hasta sus ramas lobares. Esófago torácico de características normales.

Impresión diagnóstica:
Atelectasias bibasales, mínimo derrame pleural. Fina lámina de gas del espacio retroesternal. Leve enfisema pulmonar.